Informe de TC de tórax
Descripción de hallazgos: Árbol traqueo-bronquial principal permeable. Pulmones adecuadamente insuflados, sin imágenes de condensación. Múltiples nódulos bilaterales menores de 4 mm de predominio en el lóbulo inferior izquierdo. Un nódulo de 4 mm en el lóbulo inferior derecho (imagen 231). Superficies pleurales y pericardio sin alteraciones. Corazón de tamaño normal. Grandes vasos mediastínicos de trayecto y calibre normales. No se observan linfonodos mediastínicos aumentados de tamaño. Esqueleto torácico sin lesiones traumáticas ni infiltrativas evidentes. Hernia de Bochdalek izquierda con contenido adiposo, sin signos de complicación. Imagen hipodensa de 63 mm del lóbulo hepático derecho .
Impresión diagnóstica: Pequeños nódulos pulmonares bilaterales, de naturaleza indeterminada. Imagen hipodensa del hígado, inespecífica.